TC de tórax
Hallazgos: Se logra adecuado contraste a nivel de arteria pulmonar y ramas segmentarias. No se observa defectos de llene sugerentes de trombos. La arteria pulmonar mide 30 mm, con una relación arteria pulmonar/aorta menor a 1. El resto de los grandes vasos mediastínicos presentan trayecto y calibre normal. Placas ateromatosas calcificadas aorto-coronarias y de los vasos supraaórticos. Relación VD/VI menor a 1. Corazón levemente aumentado de tamaño, a expensas de la aurícula izquierda. Calcificaciones extensas de válvula mitral. Árbol tráqueo-bronquial principal permeable. Leve engrosamiento del intersticio axial bilateral. Pulmones sin imágenes de condensación ni nódulos sospechosos. Moderado derrame pleural, densidad de agua, sin signos de loculación, mayor a derecha, asociado a atelectasia parcial del lóbulo inferior derecho y del segmento basal posterior del lóbulo inferior izquierdo. Atelectasias subsegmentarias del lóbulo medio y língula. Trazas de enfisema centrilobulillar. No se observa linfonodos mediastínicos aumentados de tamaño. Cambios degenerativos de columna dorsal, con aumento de su cifosis. Calcificación lineal de en la musculatura paravertebral izquierda, a nivel de T9. Alteración difusa de la densidad ósea, compatible con nefropatía crónica. Aumento de volumen tiroideo.
Impresión diagnóstica: Examen sin evidencias de tromboembolía pulmonar. Derrame pleural bilateral moderado. Cardiomegalia leve. Ateromatosis cálcica aortocoronaria y los vasos supraaórticos. Bocio difuso.